Tomografía computada de tórax
Hallazgos: Árbol tráqueo-bronquial principal permeable. No se observan imágenes de condensación. Opacidad nodular en vidrio esmerilado de 3 mm en el segmento apical del lóbulo superior derecho (imagen 42), que no ha variado significativamente respecto a estudios previos. Nódulo sólido subpleural de 5 mm (imagen 209) en el segmento inferior de la língula sin cambios, con el aspecto de un linfonodo intrapulmonar. Ha aparecido un pequeño nódulo de 3 mm paracisural lingular (imagen 175). Superficies pleurales y pericardio sin alteraciones. No se observa derrame pleural. Grandes vasos mediastínicos de trayecto y calibre normal. Corazón de tamaño normal. Se ha agregado una pequeña adenopatía paracardíaca derecha de 6 mm, que no se encontraba presente en estudio de noviembre de 2018. No se observa otros linfonodos mediastínicos ni hiliares aumentados de tamaño. Pequeño linfonodo en cadena mamaria interna derecha de 4mm. Esqueleto torácico sin lesiones agresivas evidentes. Reservorio de quimioterapia en región pectoral derecha, con extremo distal del catéter en la vena cava superior.
Impresión diagnóstica: Ha aparecido una pequeña opacidad nodular pericisural izquierda, indeterminada. Pudiera corresponder a un linfonodo intrapulmonar. Resto de los nódulos pulmonares sin cambios. Adenopatía paracardíaca derecha de naturaleza indeterminada.